Informe de TC de tórax

Hallazgos:
Vía aérea principal permeable. No se observan imágenes de condensación. Tres pequeños nódulos subpleurales de hasta 4 mm, que no han variado de tamaño. No han aparecido nuevos nódulos de carácter sospechoso. Superficies pleurales y pericardio sin alteraciones. Corazón de tamaño normal. Signos de trombosis crónica de las venas innominada y yugular izquierda. Venas cava superior y yugular derecha permeables. Resto de los grandes vasos mediastínicos de trayecto y calibre normales. Placas ateromatosas calcificadas en arterias coronarias, aorta y vasos supraaórticos. No se observan adenopatías mediastínicas. Nódulo tiroideo derecho de 4 mm, sin cambios. Esqueleto torácico sin lesiones destructivas evidentes. Cambios degenerativos de la columna dorsal Pequeña hernia hiatal por deslizamiento.

Impresión:
Pequeños nódulos subpleurales bilaterales, estables respecto a estudios previos. Pequeña hernia hiatal. Resto sin cambios.